Tomografía computada de tórax

Hallazgos:
Arbol traqueobronquial principal permeable. Severo engrosamiento parietal a nivel laríngeo y moderado en la tráquea superior, asociado a discreto aumento de atenuación del tejido adiposo adyacente. Traqueostomía con cánula endotraqueal bien ubicada. Imágenes lineales en el lumen de la tráquea adyacente a la traqueostomía. Secreciones en el origen del bronquio fuente izquierdo. Opacidades nodulares en vidrio esmerilado peribroncovasculares, algunas centrolobulillares, de distribución en parche, bilaterales en el LSD, LM, segmento superior del LID y LII. No se observa focos de condensación ni nódulos pulmonares sospechosos. No se observa derrame pleural. No se identifica adenopatías mediastínicas. Corazón de tamaño normal. Escaso cantidad de líquido pericárdico. Grandes vasos mediastínicos de calibre y trayecto normal. No se identifica lesiones óseas torácicas traumáticas o destructivas. Signos de edema del tejido celular subcutáneo del brazo proximal derecho

Impresión diagnóstica:
Opacidades en vidrio esmerilado pulmonares bilaterales, que pueden ser de origen inflamatorio o corresponder a focos de hemorragia alveolar. Engrosamiento parietal laríngeo y de tráquea superior de aspecto inflamatorio. Las imágenes endoluminales en la vía aérea superior pueden corresponder a secreciones o traducir compromiso inflamatorio mucoso de la vía aérea.